TC de tórax

Antecedentes clínicos:
Obs tromboembolismo pulmonar.

Hallazgos:
En el territorio vascular pulmonar no se observan defectos de llene que sugieran trombos. El tronco de la arteria pulmonar mide 27 mm. Corazón aumentado de tamaño, la relación VD - VI es menor de 1. Aorta de trayecto y calibre conservado. Placas de ateroma en la pared aórtica y en arterias coronarias. Vía aérea permeable. Moderado derrame pleural bilateral, mayor a derecha. Atelectasia en los lóbulos inferiores en relación al derrame. No se observan focos de condensación o nódulos mayores de 5 mm. Escasas septos engrosados. Linfonodos mediastínicos e hiliares de tamaño normal. Líquido libre en perihepático.

Impresión:
Examen sin evidencias de tromboembolismo pulmonar. Derrame pleural bilateral moderado mayor a derecha. Cardiomegalia. Líquido libre intraabdominal.